Tomografía computada de tórax

Descripción de hallazgos:
Tráquea y bronquios principales permeables. Líneas subpleurales y atelectasias lineales en segmentos posteriores de lóbulos inferiores de probable origen hipoventilatorio. Tenues opacidades en vidrio esmerilado parchadas peribroncovasculares en las bases pulmonares y pequeño foco de condensación subpleural en el lóbulo inferior izquierdo. No se identifican nódulos pulmonares de aspecto sospechoso. Leve engrosamiento septal liso en lóbulos inferiores, mayor a izquierda. Superficies pleurales sin alteraciones. Corazón de tamaño normal, con extensa ateromatosis cálcica coronaria. No se identifica derrame pericárdico. Grandes vasos mediastínicos de trayecto normal. La aorta ascendente mide 31 mm de diámetro y la arteria pulmonar mide 27 mm. Leves placas de ateromatosis calcificadas en la aorta ascendente y mayor compromiso calcificado y no calcificado ateromatoso en el arco aórtico y aorta descendente. Algunas calcificaciones en el origen de los vasos supraaórticos. Dilatación del istmo aórtico hasta 35 mm. No hay contacto directo de estructuras cardiacas o grandes vasos con la tabla interna del esternón (distancia mínima de 9 mm). No se observan linfonodos mediastínicos aumentados de tamaño. Esqueleto torácico sin lesiones infiltrativas. Fractura no desplazada del cuarto arco costal anterior derecho. Hernia hiatal por deslizamiento. Cálculos calcificados en la vesícula biliar. Aneurisma calcificado de 14 mm en la arteria renal izquierda.

Impresión diagnóstica:
Opacidades en vidrio esmerilado lóbulos inferiores y foco de condensación del LII, de posible origen inflamatorio. Leves signos de edema pulmonar. Ateromatosis aortocoronaria y de vasos supraaórticos. Leve dilatación del istmo aórtico. Hernia hiatal. Colelitiasis.